Informe de TC de tórax

Hallazgos:
Árbol traqueo-bronquial principal permeable. Bronquiectasias cilíndricas centrales bilaterales. Extensa panalización subpleural en ambos campos pulmonares, con gradiente ápico-basal, áreas de reticulado y bronquiolectasias por tracción. No se observa imágenes de condensación. Nódulos calcificados difusamente bilaterales, benignos. Broncolitos calcificados en el lóbulo superior derecho. No se observa nódulos sospechosos. Leve enfisema paraseptal en los lóbulos superiores. Superficies pleurales y pericardio sin alteraciones. Corazón de tamaño normal. Grandes vasos mediastínicos de trayecto y calibre normales. El tronco arteria pulmonar mide 27 mm. Múltiples placas de ateroma parcialmente calcificadas en aorta torácica y abdominal, subclavia derecha, origen de arteria mesentérica superior y coronarias. Confluencia ácigo - cava superior calcificada parcialmente. No se observa linfonodos mediastínicos aumentados de tamaño. Espondilosis dorsal. Esqueleto torácico sin lesiones infiltrativas. Secuela traumática del tercer arco costal anterior derecho. Pequeña hernia hiatal por deslizamiento. Nódulos hepáticos calcificados, de aspecto granulomatoso.

Impresión:
Enfermedad pulmonar difusa fibrosa, con patrón compatible con UIP. Ateromatosis aórtica y coronaria. Hernia hiatal por deslizamiento.